TC de tórax

Hallazgos:
Árbol traqueo-bronquial principal permeable, con pequeñas imágenes nodulares en la pared anterior de la tráquea, sin mayores cambios respecto a estudio previo. Pulmones sin imágenes de condensación. No se aprecian cambios significativos de los pequeños nódulos pulmonares, los cuales no superan los 2,5 mm. No se identifica nuevas imágenes nodulares. Superficies pleurales y pericardio sin alteraciones. No se identifica neumotórax. Corazón de tamaño normal. Grandes vasos mediastínicos de trayecto y calibre normales. Leve dilatación de arterias bronquiales hasta 2,6 mm. No se identifica linfonodos mediastínicos aumentados de tamaño. No se observa lesiones óseas traumáticas ni destructivas.

Impresión:
Examen sin cambios respecto a estudio previo.